Antecedentes clínicos:
Control de nódulo pulmonar.

Hallazgos:
El nódulo pulmonar del lóbulo inferior izquierdo no presenta cambios de morfología ni tamaño. Mide 6,3 mm de diámetro mayor. No han aparecido otros nódulos. Superficies pleurales normales. Aorta torácica y arteria pulmonar de calibre conservado. Corazón de tamaño normal. No se observan linfonodos hiliares o mediastínicos aumentados de tamaño. Estructura ósea sin lesiones.

Impresión:
Nódulo pulmonar del LII sin cambios.